Tomografía computada de tórax
Descripción de hallazgos: Aorta torácica de calibre normal, permeable, sin flap de disección, estenosis ni dilataciones aneurismáticas. Tronco de la arteria pulmonar de 27mm de diámetro. No se observan defectos de llene en el árbol arterial pulmonar compatibles con trombos. Relación VD/VI < 1. Aumento de tamaño de cámaras cardiacas izquierdas, con engrosamiento de las paredes ventriculares. Ateromatosis cálcica de coronarias. Adenopatías mediastínicas de hasta 14mm de diámetro menor paratraqueales, subaórticas y subcarinales. Adenopatía hiliar derecha de hasta 14mm. No se observa derrame pericárdico. Derrame pleural laminar bilateral. Árbol traqueo-bronquial principal permeable. Pulmones hipoinsuflados. Engrosamiento del intersticio axial y periférico de predominio en ambas bases pulmonares, asociado a opacidades en vidrio esmerilado. Nódulo pulmonar en el segmento apico-posterior del lóbulo superior izquierdo, de 3mm, sin cambios respecto a examen previo. Esqueleto torácico sin lesiones relevantes. Incidentalmente se observa aumento de la atenuación del tejido adiposo peri duodenal y peri vesicular, a nivel del bacinete.
Impresión: Signos de edema pulmonar. Cardiomegalia. Ateromatosis coronaria. Adenopatías mediastínicas. Cambios de aspecto inflamatorio a nivel periduodenal y perivesicular.